TC DE TÓRAX
HALLAZGOS: Insuflación pulmonar adecuada. Árbol traqueo bronquial principal permeable. Los pequeños nódulos pulmonares descritos en el segmento anterior del lóbulo superior derecho, segmento apical del lóbulo superior derecho y segmento basal antero medial del lóbulo inferior izquierdo, no presentan variaciones. Todos son menores de 4 mm de diámetro. No han aparecido nuevos nódulos pulmonares. Corazón de tamaño normal. Grandes vasos mediastínicos sin alteraciones. No se observan linfonodos mediastínicos aumentados de tamaño.
IMPRESIÓN: Pequeños nódulos pulmonares de naturaleza indeterminada, sin cambios.